Informe de TC de tórax
Hallazgos: Árbol traqueobronquial principal permeable. Mayor extensión de las opacidades en vidrio esmerilado de distribución peribroncovascular, de mayor densidad en el aspecto declive. Destaca la aparición de algunos focos redondeados de vidrio esmerilado en lóbulos superiores. Engrosamiento septal liso basal y apical bilateral. Reexpansión parcial de atelectasias bibasales. Derrame pleural derecho ha disminuido significativamente, aún moderado en forma bilateral. Lóculo de 8 mm de espesor en la cisura mayor. Drenajes tipo pigtail en recesos costofrénicos posteriores. Neumotórax laminar anterior derecho. Grandes vasos mediastínicos permeables y de calibre normal. Catéter venoso de inserción periférica derecho, con extremo distal insinuado en vena braquiocefálica derecha. Corazón de tamaño normal. Leve derrame pericárdico de similar cuantía. Linfonodos mediastínicos de tamaño normal. Sonda enteral con extremo distal a nivel infradiafragmático. No se han agregado lesiones óseas de aspecto agresivo.
Impresión diagnóstica: Aparición de focos de vidrio esmerilado redondeados en lóbulos superiores, hallazgo que puede estar en contexto de neumonía por COVID-19. Persisten los signos de edema pulmonar. Moderado derrame pleural bilateral, de menor cuantía y con reexpansión parcial de las atelectasias pasivas de lóbulos inferiores. Neumotórax laminar derecho. Resto sin cambios significativos que consignar.